TC DE TÓRAX
HALLAZGOS: Examen técnicamente adecuado, con buena opacificación de la arteria pulmonar y sus ramas. No se observan defectos de llene en el árbol arterial pulmonar compatibles con trombos. Tronco de la arteria pulmonar de 24 mm de diámetro. Cámaras cardiacas de tamaño conservado, con relación VD/VI < 1. Grandes vasos mediastínicos sin alteraciones. No se observan linfonodos mediastínicos aumentados de tamaño. Moderado a severo derrame pleural bilateral mayor a derecha, sin signos de loculación. No se observa derrame pericárdico. Atelectasias pasivas casi completa de los lóbulos inferiores y parciales de lóbulos superiores. Pequeños focos de condensación lingular. Esqueleto torácico sin lesiones. Catéteres venosos centrales bilaterales con extremos distales en vena cava superior.
IMPRESIÓN: Examen sin evidencias de tromboembolismo pulmonar. Pequeño foco de condensación lingular que puede estar en contexto de enferme inflamatorio - Infeccioso. Moderado a severo derrame pleural bilateral, sin signos de loculación.